TC DE TÓRAX
HALLAZGOS: Masa pulmonar en el segmento apical y anterior del LSD, que contacta ampliamente la superficie pleural mediastínica, es de contornos bien definidos, lobulada, de realce heterogéneo con el contraste. Ha crecido respecto al estudio previo, actualmente mide 52 x 84 mm en eje axial (previamente 35 x 29 mm) y oblitera el bronquio del segmento anterior y bronquio subsegmentario apical del LSD e invade la arteria para el lóbulo superior derecho. Han aparecido numerosos nódulos sólidos satélites adyacentes a la lesión (al menos 7) de hasta 6 mm. Linfonodos paratraqueales inferiores derechos e izquierdos, de similar tamaño que el estudio previo. No se observa lesiones óseas de aspecto agresivo. Múltiples nódulos de Schmorl en cuerpos vertebrales dorsales. Árbol traqueobronquial principal permeable. Persiste leve retículo en el segmento posterior del LSD, con aparición de nódulo subpleural en dicha zona, de 10 mm. Algunas opacidades irregulares en vidrio esmerilado en segmento basal lateral del LID. Corazón de tamaño normal, sin derrame pericárdico. Grandes vasos mediastínicos de trayecto y calibre habitual, ateromatosis cálcica y no cálcica aórtica y de vasos supraaórticos.
IMPRESIÓN: Masa pulmonar del LSD de mayor tamaño, con aparición de nódulos sólidos adyacentes e invasión de bronquios segmentarios y de arteria para el mismo lóbulo. .